Hallazgos:
Árbol tráqueo-bronquial principal permeable. Opacidades reticulares y áreas parcheadas en vidrio esmerilado, de predominio basal, con compromiso central y periférico, bronquioectasias y bronquioloectasias por tracción. No se observan áreas de panalización. Pequeños nódulos pulmonares bilaterales, menores a 3 mm. No se observa derrame pleural. Grandes vasos mediastínicos de trayecto y calibre normal. Ateromatosis aórtica y de arterias coronarias. Marcapaso con electrodos en ventrículo y aurícula derecha. No se observa linfonodos mediastínicos aumentados de tamaño. Linfonodo hiliar derecho calcificado. Corazón de tamaño normal.

Impresión diagnóstica:
Enfermedad pulmonar difusa con elementos de fibrosis, patrón no consistente UIP. Pequeños nódulos pulmonares bilaterales, inespecíficos. Ateromatosis aórtica y de arterias coronarias.